Tomografía computada de tórax
Descripción de hallazgos: Examen limitado por artefacto de movimiento respiratorio. Árbol traqueo-bronquial principal permeable. Derrame pleural bilateral, de moderada cuantía hacia la derecha. Disminución de volumen de ambos lóbulos inferiores asociado a atelectasia de segmento posterior rl LII y condensación más atelectasia del LID. No se observan nódulos sospechosos. Cavidades cardíacas izquierdas prominentes. Pericardio sin alteraciones. Grandes vasos mediastínicos de trayecto normal. Tronco de la arteria pulmonar mide 32 mm de diámetro. Placas de ateroma calcificadas de la aorta torácica y abdominal. No se observan linfonodos mediastínicos aumentados de tamaño. Esqueleto torácico sin lesiones traumáticas ni infiltrativas evidentes. Cambios degenerativos de la columna dorsal. Nódulos tiroideos bilaterales.
Impresión: Derrame pleural bilateral, de mayor cuantía a derecha. Condensación y atelectasias pasivas de ambos lóbulos inferiores, mayor a derecha. Aumento de diámetro del tronco de la arteria pulmonar que puede estar en contexto de una hipertensión pulmonar. Nódulos tiroideos bilaterales. Ateromatosis aórtica.